Tomografía computada de tórax
Hallazgos: Árbol traqueo bronquial principal permeable. Pulmones hipoinsuflados, con zonas de atrapamiento aéreo en lóbulo medio e inferior derecho, asocidadas a bronquios de paredes engrosadas y levemente dilatados. Micronódulos de distribución centro-lobulillar y peribronco vasculares y pequeñas áreas de ocupación del espacio aéreo multifocales, distribuidos principalmente en lóbulos inferiores y segmentos posteriores de lóbulos superiores. En el segmento basal lateral del LID se suma un nódulo pulmonar redondeado de 27 mm, con broncograma aéreo y tenue halo en vidrio esmerilado. Derrame pleural derecho y derrame pericárdico leves. Corazón de tamaño aumentado. Elongación del arco aortico, con acentuada acodadura a nivel de la emergencia de la arteria subclavia y estenosis relativa de su lumen a ese nivel (19 x 13 mm) . Aneurisma sacular a nivel istmo de 18 mm de diametro . El resto del calibre de la aorta es normal. El tronco de la arteria pulmonar mide 25 mm. Adenopatía hiliar derecha de 13 mm y 10 mm para-traqueal inferior izquierda. No se observa lesiones óseas traumáticas ni destructivas en esqueleto torácico. Pequeños focos enostósicos en algunos cuerpos vertebrales.
Impresión: Imágenes pulmonares sugerentes de cuadro de etiología inflamatoria - infecciosa como primera posibilidad. El nódulo del lóbulo inferior derecho, con halo en vidrio esmerilado hace necesario plantear la posibilidad de una Aspergillosis invasiva. Parece menos probable naturaleza neoplásica. Patrón en mosaico de perfusión compatible con enfermedad de la vía aérea pequeña. Pseucoartación y pequeño aneurisma sacular en el istmo. Derrame pleural derecho y derrame pericárdico leves.